Tomografía computada de tórax

Descripción de hallazgos:
Árbol tráqueo-bronquial principal permeable. Grandes vasos mediastínicos de trayecto y calibre normal. Leve enfisema pulmonar centrolobulillar bilateral. Pulmones bien insuflados, sin imágenes de condensación. Múltiples nódulos pulmonares bilaterales de hasta 3 mm. Dos nódulos izquierdos visibles en estudio previo ya no se observan. No se observa derrame pleural. No se observa linfonodos mediastínicos aumentados de tamaño. Corazón de tamaño normal. Hernia hiatal por deslizamiento.

Impresión diagnóstica:
Nódulos pulmonares de naturaleza indeterminada, sin cambios significativos respecto a examen previo de Mayo de 2011. Leve enfisema centrolobulillar bilateral. Hernia hiatal por deslizamiento.